Antecedentes: Neoplasia vesicular, estudio diseminación.
Descripción de hallazgos: Vía aérea central permeable. Oclusión de bronquios segmentarios en lóbulo izquierdo en ambos lóbulos inferiores, sugerente de tapón mucoso asociado a opacidades en árbol en brote, especialmente izquierda. Enfisema pulmonar leve. No observo nódulos pulmonares sospechosos. Corazón y vasos mediastínicos de calibre y trayecto normal, no hay adenopatías mediastínicas. Superficies pleurales, pericardio sin alteraciones.
Impresión: Sin evidencia de diseminación torácica. Impactación mucosa en la vía aérea asociada a signos de bronquiolitis en lóbulos inferiores.